INFORME DE TC DE TÓRAX
HALLAZGOS: Arbol traqueo bronquial principal permeable. El compromiso alveolar multifocal previamente descrito ha disminuido significativamente de densidad, persistiendo un tenue vidrio esmerilado en las áreas pulmonares previamente comprometidas. No hay variaciones en los signos de enfermedad pulmonar fibrótica ni en las estructuras del mediastino, salvo leve derrame pericárdico.
IMPRESIÓN: Vidrio esmerilado difuso bilateral concordante con el antecedente de hemorragia alveolar en evolución. Resto del estudio sin cambios significativos.